TC DE TÓRAX
HALLAZGOS: Árbol traqueo bronquial principal permeable. Pulmones bien insuflados. No se observan nódulos ni masas pulmonares. No se observa derrame pleural. Corazón de tamaño normal. Grandes vasos mediastínicos sin alteraciones. No observa linfonodos mediastínicos mayores a 10 mm. No observo adenopatías hiliares. Catéter de quimioterapia con extremo distal en vena cava
IMPRESIÓN DIAGNÓSTICA: Examen sin alteraciones.